Tomografía computada de tórax

Hallazgos:
Extenso neumomedistino asociado a enfisema intersticial pulmonar, enfisema de partes blandas cervical y de la pared torácica. Tubo endotraqueal con su extremo a 35 mm de la carina. Árbol traqueo-bronquial principal permeable. Opacidades pulmonares en vidrio esmerilado, bilaterales, de predominio periférico, con áreas de condensación en los lóbulos inferiores. No se observa derrame pleural ni neumotórax. Corazón de tamaño normal. Grandes vasos mediastínicos sin alteraciones. No se observan linfonodos mediastínicos aumentados de tamaño. Sonda enteral avanzada hasta el antro gástrico Esqueleto torácico sin lesiones.

Impresión:
Extenso neumomediastino asociado a enfisema intersticial y de partes blandas. Opacidades pulmonares en vidrio esmerilado, bilaterales, con áreas de condensación en los lóbulos inferiores, que pueden presentarse en el contexto de infección por germen oportunista.